TC DE TÓRAX

DESCRIPCIÓN DE HALLAZGOS:
Ascenso del hemidiafragma derecho. Árbol traqueo-bronquial principal permeable. No se observa focos de condensación. Bandas atelectásicas bibasales y atelectasia segmentaria basal posterior derecha. No se observa nódulos pulmonares de morfología sospechosa. Superficies pleurales y pericardio sin alteraciones. Corazón de tamaño normal. Placas de ateroma calcificadas en coronarias. Stent en arteria DA. Grandes vasos mediastínicos de trayecto y calibre normales. No se observa adenopatías. Esqueleto torácico sin lesiones de aspecto traumático o infiltrativo evidentes.

IMPRESIÓN DIAGNÓSTICA:
Atelectasias bibasales. Ateromatosis aortocoronaria.